TC DE TÓRAX
DESCRIPCIÓN DE HALLAZGOS: Examen técnicamente adecuado, con buena opacificación de la arteria pulmonar y sus ramas. Defectos de llene centrales asociado a dilatación de las ramas para los segmentos basales del lóbulo inferior derecho, y basales anteromedial y posterior del lóbulo inferior izquierdo. Tronco de la arteria pulmonar de 20 mm de diámetro. Cámaras cardiacas de tamaño conservado, con relación VD/VI < 1. Grandes vasos mediastínicos sin alteraciones. Catéter de reservorio pectoral derecho con extremo distal en aurícula derecha. No se observan linfonodos mediastínicos aumentados de tamaño. Superficies pleurales y pericardio sin alteraciones. Árbol traqueo-bronquial principal permeable. Pulmones adecuadamente insuflados. Opacidades en vidrio esmerilado bibasales, de base pleural, asociado a leve disminución de volumen. Esqueleto torácico sin lesiones traumáticas ni infiltrativas evidentes.
IMPRESIÓN DIAGNÓSTICA: Tromboembolismo pulmonar agudo segmentaria bilateral en ramas para los segmentos basales del lóbulo inferior derecho, y basales anteromedial y posterior del lóbulo inferior izquierdo, sin signos de sobrecarga. Probables infartos pulmonares bibasales.